Tomografía computada de tórax
Hallazgos: Aorta torácica de calibre y trayecto conservados en todos sus segmentos. Pequeña placa calcificada en la porción sinusal. Medidas de la aorta: Segmento Medida (mm) Anillo valvular aórtico 24 x 18 Porción sinusal 34 x 32 x 32 Unión sino-tubular 33 x 31 Aorta ascendente proximal 39 x 38 Aorta ascendente distal 34 x 28 Arco aórtico transverso 28 x 26 Arco aórtico distal 27 x 25 Istmo 25 x 25 Aorta descendente 24 x 23 Aorta infradiafragmática 21 x 20 Aorta a la altura del tronco celíaco 21 x 20 Aorta a la altura de la arteria mesentérica superior 19 x 19 Aorta a la altura de las arterias renales 18 x 17 Aorta infrarrenal 17 x 16 Tronco de la arteria pulmonar de 29 mm de diámetro. Corazón de tamaño normal. Linfonodos mediastínicos de tamaño normal. Superficies pleurales y pericardio sin alteraciones. Árbol traqueo-bronquial principal permeable. Pulmones adecuadamente insuflados, sin imágenes de condensación ni nódulos. Cambios de aspecto post quirúrgico en el lóbulo superior derecho. Esqueleto torácico sin lesiones.
Impresión diagnóstica: Examen sin evidencias de aneurisma aórtico. Ateromatosis cálcica aórtica leve.